Tomografía computada de tórax

Antecedentes clínicos:
Obs enfermedad pulmonar intersticial.

Hallazgos:
Vía aérea permeable y de calibre normal. Parénquima sin focos de condensación ni nódulos mayores de 5 mm. Superficies pleurales normales. Aorta de trayecto y calibre normal. Arteria pulmonar de calibre conservado. Corazón de tamaño normal. Dos pequeñas imágenes hipodensas adyacentes a la aurícula derecha, que corresponden a quistes o divertículos pericárdicos. Linfonodos hiliares y mediastínicas de tamaño normal. Hernia hiatal por deslizamiento. Aparente engrosamiento parietal concéntrico a este nivel No se identifican adenopatías regionales. Estructura ósea sin lesiones destructivas o infiltrativas.

Impresión:
Hernia hiatal con aparente engrosamiento parietal. Se sugiere evaluación dirigida. No se observan signos de enfermedad pulmonar intersticial.